Informe de TC de tórax

Descripción de hallazgos:
Regresión casi completa del foco de condensación del segmento anterior del lóbulo superior izquierdo, el que actualmente presenta densidad en vidrio esmerilado. Enfisema paraseptal y centrolobulillar bilateral. Actualmente no se observan defectos de llene sugerentes de trombos. Arteria pulmonar a nivel de la bifurcación de calibre normal. Cámaras cardiacas izquierdas aumentadas de tamaño, sin desviación de septo y con relación VD/VI menor a 1. Reflujo importante en la vena cava inferior que llega hasta las venas hepáticas. Grandes vasos mediastínicos de trayecto y calibre normales. Placas de ateroma de aorta y troncos arteriales supraaórticos, una de ellas con aspecto ulcerado distal a la emergencia de la subclavia izquierda. Calcificaciones coronarias. Linfonodos mediastínicos de menor de menor tamaño que en estudio previo, destacando linfonodos paratraqueal inferior izquierdo e hiliar derecho que miden 10 y 12 mm. No se observa derrame pleural. Árbol tráqueo-bronquial principal permeable, con secreciones mucosas. Traqueocele sin cambios.

Impresión diagnóstica:
Examen sin evidencia actual de tromboembolismo pulmonar. Regresión casi completa del foco de condensación lingular. Enfisema pulmonar bilateral. Cardiomegalia con dilatación de cavidades izquierdas. Ateromatosis aórtica, de vasos supraaórticos y de arterias coronarias.